Informe de TC de tórax

Hallazgos:
Árbol traqueo-bronquial principal permeable. Opacidades en vidrio esmerilado difusas bilaterales, de distribución predominantemente periférica, mayores en segmentos basales de los lóbulos inferiores, comprometen todos los lóbulos, algunos tienen morfología algo nodular, otros presentan leve engrosamiento septal asociado que da un patrón "en empedrado". No se observa condensaciones. Superficies pleurales y pericardio sin alteraciones. Corazón de tamaño normal. Grandes vasos mediastínicos de trayecto y calibre normales. No se observan linfonodos mediastínicos aumentados de tamaño. Esqueleto torácico sin lesiones traumaticas ni destructivas. Disminución difusa de la densidad hepática, compatible con esteatosis.

Impresión diagnóstica:
Hallazgos altamente sospechosos de neumonia COVID19.